TC de tórax

Descripción de hallazgos:
Examen realizado con el paciente en prono. Tubo traqueal bien situado. Condensación y atelectasia del segmento anterior del LSD y medial del LM. Condensación y atelectasia gran parte del LSI con respeto del segmento ápico posterior. Luego del uso de contraste endovenoso no se observan focos de necrosis, sin embargo la atenuación es algo heterogénea con un foco de mayor densidad hacia el segmento anterior. Condensación y atelectasia del segmento anteromedial izquierdo. En el resto del parénquima se observa atenuación en vidrio esmerilado, parcheado, de predominio peribroncovascular. Leve derrame pleural bilateral. Grandes vasos del mediastino trayecto y calibre conservado. No se observan signos de tromboembolismo. Vía venosa con extremo en vena cava superior. Corazón de tamaño normal. No se observan linfonodos hiliares o mediastínicos aumentados de tamaño. Disminución de altura de los cuerpos vertebrales de T10 y T12 en la plataforma superior, con conservación del muro posterior. Quiste renal derecho.

Impresión:
Condensación de gran parte el LSI, regiones anteriores en el pulmón derecho y segmento anteromedial izquierdo. Focos de vidrio del lado de aspecto inflamatorio en el resto del parénquima pulmonar. Leve derrame pleural bilateral.